ANTECEDENTES:
Baja de peso. Anemia crónica. Obs neoplasia.

DESCRIPCIÓN DE HALLAZGOS:
Tráquea y bronquios permeables. No se observan focos de condensación ni nódulos mayores de 3 mm. No se observa derrame pleural. Aorta torácica y arteria pulmonar de calibre conservado. No se observan adenopatías hiliares o mediastínicas. Estructura ósea sin lesiones destructivas o infiltrativas.

IMPRESIÓN DIAGNÓSTICA:
Examen sin hallazgos sugerentes de una enfermedad neoplásica en el tórax.